TC de tórax
Hallazgos: Vía aérea principal permeable, con algunas secreciones en los bronquios principales. No se observa focos de condensación. Extenso enfisema pulmonar de predominio paraseptal y algunos quistes pulmonares, con bulas en los lóbulos superiores que alcanzan hasta 45 mm. Nódulo sólido de 7 mm en el segmento apical de lóbulo superior derecho (imagen 120). Otros pequeños nódulos bilaterales de hasta 4 mm. No se observa nódulos pulmonares sospechosos. Opacidades en vidrio esmerilado en las regiones inferiores de los campos pulmonares, de predominio periférico. No se observa panalización. No se observa derrame pleural. Calcificaciones pleurales en el segmento apicoposterior del lóbulo superior izquierdo y en el segmento posterior del lóbulo superior derecho, inespecíficas. Grandes vasos mediastínicos permeables de calibre conservado. Calcificaciones parietales aórticas. Corazón de tamaño normal. Calcificaciones coronarias. No se observa derrame pericárdico. Linfonodos mediastínicos subaórticos, paratraqueales inferiores bilaterales, subcarinales e hiliares bilaterales aumentados de tamaño hasta 17 mm. Esqueleto torácico esqueleto torácico sin lesiones destructivas. Cálculo calcificado de 14 mm en el conducto cístico asociado a leve dilatación de la vía biliar extrahepática. Cicatrices renales derechas, con una gruesa calcificación cortical.
Impresión: Enfisema pulmonar bulboso severo y signos de enfermedad pulmonar difusa sin elementos de fibrosis, posiblemente corresponda a una neumonía descamativa (DIP). Adenopatías hiliares y mediastínicas. Pequeños nódulos pulmonares bilaterales de naturaleza indeterminada. Ateromatosis aortocoronaria. Litiasis de vía biliar extrahepática.